Informe de TC de tórax
Hallazgos: La masa pulmonar en el lóbulo inferior izquierdo ha aumentado de tamaño. Previamente media 3.9 x 2.6 y actualmente mide 6.7 x 4.5 cm en los mismos diámetros. El nódulo pulmonar descrito en el segmento antero medial del lóbulo inferior izquierdo, actualmente es parte de la masa visible. No se visualizan otros nódulos pulmonares. En la región hiliar izquierda actualmente se observa una adenopatía de 7 mm que no estaba presente en examen anterior. Linfonodo subcarinal no presenta cambios de tamaño. Han aparecido adenopatías en la ventana aorto pulmonar y región paratraqueal izquierda de hasta 1.9 cm. Corazón de tamaño normal. Ateromatosis aórtica y de arterias coronarias. No se observan lesiones óseas.
Impresión diagnóstica: Aumento de tamaño de la masa del lóbulo inferior izquierdo. Aparición de adenopatías hiliar izquierda, ventana aorto pulmonar y paratraqueales izquierdas.